TC de tórax
Hallazgos: Árbol traqueo bronquial principal de calibre conservado y permeable. Catéter de quimioterapia subclavio izquierdo con su extremo distal en vena cava superior. No se identifican masas pulmonares ni condensaciones. No hay derrame pleural ni neumotórax. Aorta torácica, tronco de arteria pulmonar y troncos arteriales supraaórticos de calibres normales y permeables. Corazón de tamaño normal, sin derrame pericárdico. No se observan adenopatías mediastínicas.
Impresión: Examen sin signos de diseminación secundaria intra-torácica.